TC de tórax

Hallazgos:
Árbol tráqueo-bronquial principal permeable. Discreto engrosamiento bilateral de las paredes bronquiales. Pulmones sin imágenes de condensación. Nódulo de 5 mm en el segmento basal anteromedial del lóbulo inferior izquierdo, sin cambios respecto a estudio previo. Atelectasia subsegmentaria en lóbulo medio. No se observa derrame pleural. No se observa linfonodos mediastínicos aumentados de tamaño. Grandes vasos mediastínicos de trayecto y calibre normales. Calcificaciones parietales aórticas y de arterias coronarias. Corazón de tamaño normal. Válvula aórtica protésica. Cambios posquirúrgicos de cirugía de revascularización miocárdica. Suturas metálicas de esternotomía, bien posicionadas. Hernia hiatal por deslizamiento.

Impresión:
Nódulo pulmonar izquierdo de naturaleza indeterminada, sin cambios respecto a examen previo. Hernia hiatal. Ateromatosis aorto-coronaria.